TC de tórax
Hallazgos: Vía aérea central principal permeable. No se identifica imágenes de condensación. Pequeño nódulo pulmonar de 3 mm en segmento posterior del lóbulo superior derecho (imagen 119). No se identifican otros nódulos pulmonares. Corazón de tamaño normal. Linfonodos mediastínicos y axilares de tamaño normal. Tejido tímico en mediastino de características habituales. Grandes vasos mediastínicos de calibre y trayecto normal. Superficies pleurales y pericardio sin alteraciones. Esqueleto torácico sin lesiones de lesiones evidentes.
Impresión: Pequeño nódulo pulmonar, indeterminado. Resto sin hallazgos patológicos.